INFORME DE TC DE TÓRAX

HALLAZGOS:
Examen técnicamente adecuado, con buena opacificación de la arteria pulmonar y sus ramas. No se observa defectos de llene en el árbol arterial pulmonar compatibles con trombos. El tronco de la arteria pulmonar mide 28 mm de diámetro. Cámaras cardiacas de tamaño conservado, con relación VD/VI < 1. Grandes vasos mediastínicos de trayecto y calibre normal. Leve ateromatosis cálcica de vasos supraaórticos y del arco aórtico. No se observa linfonodos mediastínicos aumentados de tamaño. Superficies pleurales y pericardio sin alteraciones. Arbol traqueo-bronquial principal permeable. Opacidades en vidrio esmerilado asociadas a engrosamiento septal intralobulillar, con patrón “en empedrado” que comprometen todos los lóbulos pulmonares, mayores en los lóbulos superiores y de distribución predominantemente periférica. Se asocian a focos de condensación en el segmento posterior del LSD, língula, segmentos superiores y basales posteriores de ambos lóbulos inferiores. Bandas parenquimatosas subpleurales en la base del LID. El compromiso del parénquima es de aproximadamente un 30-40%. Esqueleto torácico sin lesiones de aspecto agresivo. Esteatosis hepática.

IMPRESIÓN DIAGNÓSTICA:
Examen sin evidencia de tromboembolismo pulmonar. Hallazgos compatibles con neumonía por COVID 19. Ateromatosis aórtica y de vasos supraaórticos. Esteatosis hepática.